Hallazgos: Vía aérea principal permeable, de pared levemente engrosada. Atelectasias subsegmentarias bibasales y lingular. No se observa imágenes de condensación ni nódulos sospechosos. Opacidades nodulares centrolobulillares, peribroncovasculares, algunas en distribución en árbol en brote, principalmente en el LSD y segmentos superiores de ambos lóbulos inferiores, probablemente de origen inflamatorio-infeccioso. Pequeña opacidad en vidrio esmerilado en el lóbulo superior izquierdo, subpleural de 3 mm, sin cambios. Superficies pleurales y pericardio sin alteraciones. Corazón de tamaño normal. Calcificaciones coronarias. Aumento del diámetro de la arteria pulmonar mide hasta 33 mm. Aorta de calibre normal. Placas parietales calcificadas en aorta y vasos supra-aórticos. No se observa linfonodos aumentados de tamaño. Esqueleto torácico sin lesiones infiltrativas evidentes. Marcapasos en región pectoral izquierda con electrodos en aurícula y ventrículo derechos. Tiroides aumentada de tamaño, con un nódulo calcificado en su lóbulo derecho e imágenes hipodensas de hasta 10 mm en ambos lóbulos, sin cambios. En el páncreas se identifican dos lesiones hipodensas la mayor en la cola de 44 mm (previamente 42 mm) y la otra en la unión del cuerpo y cola de 16 mm también presente en estudio previo.
Impresión diagnóstica: Signos de bronquiolitis exudativa. Atelectasias subsegmentarias bibasales y lingular. Signos de hipertensión pulmonar. Ateromatosis aorto-coronaria y de vasos supraaórticos. Bocio difuso. Quistes pancreáticos conocidos.